Hallazgos: Tráquea y árbol bronquial principal permeable. Se mantienen las tenues opacidades reticulares periféricas en la base izquierda. Nódulo en vidrio esmerilado de 5 mm en el segmento ápicoposterior del lóbulo superior izquierdo (imagen 84), sin cambios. Engrosamiento de cisura menor, presente en estudio previo. Se mantienen atelectasias lineales en lóbulo superior derecho y lóbulo medio. No se observan focos de condensación. No se observa derrame pleural ni neumotórax. Corazón de tamaño normal. No se observa derrame pericárdico. Grandes vasos mediastínicos de calibre y trayecto conservados. El tronco de la arteria pulmonar mide 25 mm. Ateromatosis calcificada del arco aórtico y aorta descendente. No se observa dilatación esofágica, pequeña hernia hiatal por deslizamiento No se observan linfonodos mediastínicos aumentados de tamaño. Leve retrolistesis de L2 sobre L3. Espondilosis y osteocondrosis de la columna dorsolumbar.
Impresión: Alteración pulmonar intersticial de limitada extensión, estable. Nódulo pulmonar, estable. Ateromatosis aórtica.